Hallazgos:
Árbol tráqueo-bronquial principal permeable. Aorta ascendente de 31 mm de diámetro, aorta descendente de 19 mm de diámetro, tronco de la arteria pulmonar de 22 mm de diámetro. Todos los valores en rango normal. Calcificaciones parietales en arco aórtico Corazón de tamaño normal. Esófago de trayecto normal, sin engrosamiento parietal ni compresión extrínseca evidente. Disminución de volumen de los lóbulos superiores de disposición lineal paralela al contorno del mediastino. Nódulo pulmonar subpleural de 9 mm, que no realza con el medio de contraste, en el segmento basal posterior del LID. Nódulo de 3 mm en el segmento superior del LID Superficies pleurales sin alteraciones. Linfonodos mediastínicos de tamaño normal. En segmentos superiores del abdomen se observan adenopatías paraaórticas y periceliacas. Esqueleto torácico sin lesiones. Elemento metálico quirúrgico lineal de disposición oblicua en mediastino anterosuperior. Suturas metálicas de esternotomía. Las dos más cefálicas se encuentran discontinuas. Clips quirúrgicos en pericardio. Clips quirúrgicos en abdomen, próximos al riñón izquierdo. No se identifica el bazo.

Impresión diagnóstica:
Secuelas actínicas en los lóbulos superiores. Nódulos pulmonares de naturaleza indeterminada en el LID. Adenopatías paraaórticas y periceliacas.